Descripción de hallazgos: Arbol tráqueo bronquial principal permeable. Acúmulo de secreciones en tráquea distal pre-carinal. Nódulos pulmonares bilaterales calcificados de aspecto residual. Finas bandas atelectásicas en el lóbulo inferior izquierdo y lóbulo medio. No se observa focos de condensación. No se observa derrame pleural. Cámaras cardíacas de tamaño normal. Calcificaciones parietales aórticas. Algunos linfonodos mediastínicos calcificados.